Tomografía computada de tórax

Hallazgos:
Árbol tráqueo-bronquial principal permeable. Pulmones bien insuflados, sin imágenes de condensación u opacidades en vidrio esmerilado. Densidades irregulares periféricas en ambos lóbulos superiores, que impresiona de características cicatricial. Nódulo calcificado de 6 mm en segmento basal anterior del lóbulo inferior derecho. No se observa derrame pleural. Grandes vasos mediastínicos de trayecto y calibre normal. Corazón de tamaño normal. Leve cantidad de líquido pericárdico. Linfonodos mediastínicos levemente aumentados de tamaño. Las adenopatías subcarinales tienen centro hipodenso Cáteter de QMT con su lumen distal en vena cava superior. Linfonodos cervicales aumentados de tamaño.

Impresión diagnóstica:
Examen sin evidencia de cuadro infeccioso del parénquima pulmonar. Adenopatías mediastínicas y cervicales inferiores. Leve derrame percárdico.